TC de tórax

Descripción de hallazgos:
Examen técnicamente adecuado, con buena opacificación de la arteria pulmonar y sus ramas. Tenues defectos de llene en la arteria interlobar derecha y en la rama para el segmento basal posterior del LID, compatibles con trombos. Tronco de la arteria pulmonar de 31 mm de diámetro. Relación VD/VI < 1. Ambos valores en rango normal. Ateromatosis cálcica aórtica, de arterias coronarias y de troncos arteriales supraaórticos. Corazón de tamaño normal. Linfonodos paratraqueales de hasta 12 mm.. Superficies pleurales y pericardio sin alteraciones. Árbol traqueo-bronquial principal permeable. Condensación atelectásica del segmento basal posterior del LID. Esqueleto torácico sin alteraciones significativas

Impresión:
Tromboembolismo pulmonar a nivel de la arteria interlobar derecha y en la rama para el segmento basal posterior del LID, sin signos de sobrecarga ventricular derecha. Condensación atelectásica del segmento basal posterior del LID. Ateromatosis cálcica aórtica, de arterias coronarias y de troncos arteriales supraaórticos.